TOMOGRAFÍA COMPUTADA DE TÓRAX
HALLAZGOS: Leve artefacto de movimiento respiratorio. Vía aérea principal permeable. Opacidades de relleno alveolar mal definidas de predominio peribroncovascular bilaterales, mayores en los lóbulos inferiores, asociadas a algunas densidades centrolobulillares. Pequeños nódulos subpleurales bilaterales de hasta 3 mm. Nódulos calcificados en la língula, benignos. No se observa derrame pleural ni neumotórax. Grandes vasos mediastínicos de trayecto y calibre normales, con algunas placas de ateroma calcificadas parietales aórticas y en troncos supraaórticos. Corazón de tamaño normal. Calcificaciones en anillo valvular aórtico. Linfonodos mediastínicos de tamaño normal.
IMPRESIÓN: Opacidades de relleno alveolar pulmonares bilaterales, posiblemente de naturaleza inflamatoria - infecciosa. Ateromatosis cálcica aórtica y de troncos supraaórticos.